Hallazgos:
Árbol traqueobronquial principal permeable. No se observan imágenes de condensación. No se observa derrame pleural ni neumotórax. Grandes vasos mediastínicos de calibre normal. Linfonodos mediastínicos de tamaño normal. Corazón de tamaño normal. No se observa derrame pericárdico.

Impresión diagnóstica:
Examen sin hallazgos patológicos.